TC DE TÓRAX

HALLAZGOS:
Tráquea y bronquios principales permeables. Nódulo de 3 mm del lóbulo superior derecha a permanecido estable y no se observa nuevos nódulos sospechosos. Opacidad peri bronquial en el segmento apical del lóbulo superior derecho, y dos pequeños focos de aumento de la densidad en vidrio esmerilado en el segmento superior del lóbulo inferior izquierdo, posiblemente de origen inflamatorio. Derrame pleural bilateral de leve cuantía. Adenopatía retro crural derecha permanece de similares características y su diámetro actual es 21 mm (antes 20 mm). Una adenopatía para aórtica izquierda que en el estudio previo media 8 mm y en el actual mide 13 mm, compuesta casi completamente por tejido adiposo. No se observa aparición de nuevas adenopatías. No observo derrame pericárdico. Aorta de la arteria pulmonar de calibre normal.

IMPRESIÓN:
Leve disminución de tamaño de una adenopatía y leve aumento de otra adenopatía a nivel mediastínico. No hay aparición de nódulos pulmonares sospechosos, pequeño nódulo del lóbulo superior derecho estable. Leve derrame pleural bilateral, no evidente en estudio previo.